Tomografía computada de tórax

Hallazgos:
Tráquea y bronquios principales permeables. Dilatación cilíndrica de bronquios de ambos lóbulos inferiores, sin engrosamiento bronquial asociado. Pequeña condensación subpleural periférica en el segmento lateral del lóbulo inferior izquierdo. No se observa derrame pleural. En el mediastino los grandes vasos presentan configuración y calibre conservado. Corazón de tamaño normal. No se observan linfonodos hiliares o mediastínicos aumentados de tamaño.

Impresión:
Bronquiectasias basales bilaterales. Pequeña condensación periférica en el lóbulo inferior izquierdo.